Informe de TC de tórax
Hallazgos: Árbol traqueo bronquial principal permeable. Atelectasia subsegmentarias de los segmentos apical y anterior del lóbulo superior derecho en el segmento basal posterior del lóbulo inferior derecho y segmento inferior lingular. No se observan imágenes de condensación ni nódulos sospechosos. Superficies pleurales y pericárdicas sin alteraciones. Grandes vasos mediastínicos de trayecto y calibre conservados. Persisten los signos de trombosis venosa crónica del tronco braquiocefálico izquierdo y parcial de vena yugular izquierda y subclavia ipsilateral. Corazón de tamaño normal. No se observan linfonodos mediastínicos aumentados de tamaño. Linfonodo paratraqueal superior derecho informado en examen previo, actualmente mide 5 mm. No se observan lesiones óseas de aspecto agresivo. Reservorio de quimioterapia subcutáneo en hemitórax superior izquierdo.
Impresión diagnóstica: Sin evidencias de diseminación torácica.